TC de tórax

Descripción de hallazgos:
Esófago de calibre conservado, con contenido en su interior. Árbol tráqueo-bronquial principal permeable. Calcificaciones parietales aorticas. Grandes vasos mediastínicos de trayecto y calibre normal. Numerosos nódulos pulmonares sólidos, el mayor de ellos de 13 mm en el lobulo superior derecho. No se observa derrame pleural. Linfonodos mediastínicos calcificados. Corazón de tamaño normal. Signos de espondilosis dorsal.

Impresión diagnóstica:
Múltiples nódulos pulmonares sugerentes de implantes secundarios. Ateromatosis calcica de la aorta.